Informe de TC de tórax

Hallazgos:
Arbol traqueobronquial principal permeable. Pequeños focos de condensación pulmonar periférica del aspecto posterior de ambas bases pulmonares asociado a opacidades lineales de aspecto hipoventilatorio. No se evidencia neumotórax. Mínima cantidad de derrame pleural bilateral algo mayor a izquierda. Grandes vasos mediastínicos de calibre y trayecto conservado. No se evidencian adenopatías mediastínicas. Corazón de tamaño normal.

Impresión:
Escasa cantidad de derrame pleural bilateral algo mayor a izquierda asociado a fenómenos hipoventilatorios pulmonares bibasales.